TC de tórax
Hallazgos: Árbol tráqueo-bronquial principal permeable. Grandes vasos mediastínicos de trayecto y calibre normales, la aorta ascendente tiene calcificaciones gruesas en su pared y mide 34mm, la porción descendente mide 21mm. El tronco de la arteria pulmonar mide 23 mm. Circulación colateral en la pared torácica izquierda. Imagen de trombo adherido a la región distal del catéter de hemodiálisis. Pulmones moderadamente insuflados, con imagen sugerente de atelectasia paracisural izquierda. Pequeña opacidad nodular subpleural de 4 mm en el LSD. Disminución de volumen del LID. Bronquiectasias cilíndricas en ambos lóbulos inferiores. Linfonodos mediastínicos paraaorticos y paratraqueales impresionan de tamaño limítrofe, hasta 10 mm. No se observa derrame pleural. Corazón de tamaño normal.
Impresión diagnóstica: Pequeña opacidad nodular derecha posiblemente benigna. Bronquiectasias cilíndricas basales. Trombosis parcial en vena cava superior en relación al catéter de hemodiálisis.